Tomografía computada de tórax

Hallazgos:
Vía aérea principal permeable. Secreciones traqueales de leve mayor cuantía que en estudio previo. No han aparecido focos de condensación. Persiste el derrame pleural bilateral, moderado a derecha y laminar a izquierda asociado a atelectasias pasivas del lóbulo inferior derecho y subsegmentarias del lóbulo inferior izquierdo, lo cual no ha variado significativamente. Corazón de tamaño normal. Leve derrame pericárdico, que ha aumentado discretamente. Grandes vasos mediastínicos de trayecto y calibre normal. Material de hemostasia en relación al esófago, sin cambios. No se observan adenopatías. Esqueleto torácico sin lesiones. Sonda de alimentación avanzada a duodeno. Vías venosas centrales en vena cava superior. Persisten edema del tejido subcutáneo de la pared torácica y el discreto enfisema de las partes blandas cervicales derechas en relación a la inserción del catéter.

Impresión diagnóstica:
Leve aumento del derrame pericárdico. No se han agregado focos de condensación. Moderado derrame pleural derecho con atelectasia lobar inferior, sin cambios. Resto sin cambios significativos que consignar.